TC de tórax
Hallazgos: Árbol traqueo-bronquial principal permeable. No se observan imágenes de condensación ni nódulos sospechosos. Banda parenquimatosa fibrocicatricial de hasta 3 mm de grosor en el segmento posterior del lóbulo superior derecho, que determina bronquiectasias y bronquiolectasias varicosas y cilíndricas por tracción, y retrae levemente la cisura mayor. Superficies pleurales y pericardio sin alteraciones. Corazón de tamaño normal. Grandes vasos mediastínicos de trayecto y calibre normales. No se observan linfonodos mediastínicos ni hiliares aumentados de tamaño. Esqueleto torácico sin lesiones de aspecto agresivo. Destaca morfología en H de los cuerpos vertebrales cervicales y torácicos altos.
Impresión diagnóstica: Cambios fibrocicatriciales del lóbulo superior derecho. Morfología en H de cuerpos vertebrales cérvico-torácicos. Se sugiere descartar patología sistémica.